INFORME DE TC DE TÓRAX

HALLAZGOS:
Árbol traqueo-bronquial principal permeable. Traqueocele posterolateral derecho de 11 x 5 mm. Engrosamiento parietal bronquial bilateral. Bronquiectasias quísticas asociado a disminución de volumen y pequeños nódulos calcificados en los segmentos apical y posterior del lóbulo superior derecho, superior del lóbulo inferior derecho y, en menor medida, apicoposterior del lóbulo superior izquierdo, de aspecto secuelar. Engrosamiento reticular intralobulillar asociado a opacidades en vidrio esmerilado, con algunas bronquiectasias y bronquiolectasias por tracción, sin panalización, este compromiso es predominantemente basal, tanto peribroncovascular como periférico. Patrón de atenuación en mosaico pulmonar bilateral, con vidrio esmerilado parcheado y áreas hipodensas con menor calibre de vasos. Pequeños nódulos en vidrio esmerilado en el lóbulo inferior izquierdo en el segmento basal lateral, de hasta 7 mm, inespecíficos. Leve enfisema pulmonar paraseptal y mínimo centrolobulillar. No se observa derrame pleural ni pericárdico. Calcificaciones pleurales basales derechas, con gruesa placa calcificada diafragmatica de 51 x 16 mm. Cardiomegalia a expensas de las cámaras derechas. Ateromatosis aortica, de vasos supraaorticos y coronarias. Calcificaciones en el plano valvular aórtico. El tronco de la arteria pulmonar mide 31 mm. Adenopatías mediastinicas e hiliares bilaterales, de hasta 13 mm en el hilio izquierdo, algunos linfonodos están calcificados. En el esqueleto torácico no se observan lesiones óseas destructivas. Cambios degenerativos en la columna cervicotoracica. Pequeña hernia hiatal por deslizamiento. Disminución difusa de la densidad hepática, compatible con esteatosis. Nódulo suprarrenal izquierdo de 12 mm, compatible con adenoma.

IMPRESIÓN:
Enfermedad pulmonar intersticial difusa fibrosante, con patrón no consistente con neumonía intersticial usual. Cambios de aspecto secuelar tuberculoso en lóbulos superiores. Calcificaciones pleurales derechas, inespecíficas, considerar secuelas y exposición a asbesto. Signos de enfermedad de la vía aérea pequeña. Dilatación de cámaras cardíacas derechas y leve del tronco de la arteria pulmonar, que pueden reflejar hipertensión pulmonar. Adenopatias hiliares y mediastínicas. Ateromatosis aortica, de vasos supraaorticos y coronarias. Pequeña hernia hiatal.